Tomografía computada de tórax
Antecedentes clínicos: Nódulo pulmonar LM y língula. Se dispone tomografía computada de 2017 y febrero de 2018.
Descripción de hallazgos: Tráquea y bronquios de calibre normal, permeables. Pequeños nódulos de 3 mm en lóbulo medio y língula, que no han variado de tamaño respecto de controles previos. Nódulo calcificado lóbulo superior derecho, benigno. No se han agregado nuevas lesiones nodulares pulmonares ni áreas de condensación. Tenue vidrio esmerilado subpleural en el lóbulo inferior derecho, inespecífico, sin cambios desde 2017. No se observa derrame pleural. Corazón de tamaño normal. Calcificaciones en arterias coronarias. Arteria pulmonar de calibre normal. Aorta calibre normal, con placas de ateroma calcificadas parietales y en tronco vasculares supraaórticos. No se identifica adenopatías en el mediastino. No se han agregado lesiones óseas destructivas.
Impresión: Nódulos pulmonares bilaterales, estables desde el 2017, presuntamente benignos. Ateromatosis aortocoronaria.